Descripción de hallazgos: Se observa cateter venoso central ingresando por la vena yugular interna derecha y con su extremo distal en la vena cava superior. Arbol tráqueo bronquial principal permeable. Engrosamiento bronquial bilateral. Pulmones adecuadamente insuflados. Se observa opacidad en vidrio esmerilado de predominio perihiliar bilateral y simetrico, sin un predominio cefalico o caudal, con respeto de las areas perifericas y asociado a un foco de condensacion en las regiones posteriores y en el segmento superior del lobulo inferior izquierdo. Leve derrame pleural bilateral, simétrico. Corazón levemente aumentado de tamaño. Leve derrame pericardico. Grandes vasos mediastinicos de trayecto y calibre normales. Como variante anatomica se aprecia origen aortico de la arteria vertebral izquierda. Se observa aumento del numero de linfonodos mediastinicos, el mayor a nivel paratraqueal izquierdo, de hasta 9 mm de diametro. Esqueleto torácico sin lesiones.
Impresión: Las alteraciones descritas plantean el diagnóstico diferencial entre un edema pulmonar y una neumonia eosinófila aguda, considerando el antecedente de eosinofilia. Leve derrame pericárdico.